INFORME DE TC DE TÓRAX

HALLAZGOS:
Vía aérea principal permeable. Múltiples nódulos pulmonares bilaterales, distribuidos al azar, que han aumentado de tamaño respecto a tomografía previa. A modo de ejemplo, el del segmento basal anterior del lóbulo inferior derecho aumentó de 14 a 17 mm y en lóbulo inferior izquierdo han aumentado de 14 a 16 mm y de 9 a 16 mm. No se observa derrame pleural. Corazón de tamaño normal. Grandes vasos mediastínicos de calibre y trayectos normales. En tronco de la arteria pulmonar mide 27 mm y la aorta ascendente mide 31 mm. Linfonodos mediastínicos periesofágicos y paratraqueal inferior derecho de mayor tamaño que en examen previo, éste último mide 16 mm (previo 12 mm) en su eje menor. Esqueleto torácico sin lesiones destructivas. Reservorio subcutáneo pectoral izquierdo con catéter con extremo en vena cava superior.

IMPRESIÓN DIAGNÓSTICA:
Nódulos pulmonares bilaterales y adenopatías mediastínicas de mayor tamaño que en examen previo.